Descripción de hallazgos: Examen técnicamente adecuado, con buena opacificación de la arteria pulmonar y sus ramas. No se observan defectos de llene en el árbol arterial pulmonar compatibles con trombos. Tronco de la arteria pulmonar de 27 mm de diámetro. Cámaras cardiacas de tamaño conservado, con relación VD/VI < 1. Grandes vasos mediastínicos sin alteraciones. No se observan linfonodos mediastínicos aumentados de tamaño. Superficies pleurales y pericardio sin alteraciones. Árbol traqueo-bronquial principal permeable. Pulmones adecuadamente insuflados, sin imágenes de condensación ni nódulos de carácter sospechoso. Focos parcheados en vidrio esmerilado en el segmento apicoposterior del lóbulo superior izquierdo, puede estar en contexto inflamatorio infeccioso. Trazas de enfisema principalmente en el lóbulo superior derecho. Esqueleto torácico sin lesiones.
Impresión: Examen sin evidencias de tromboembolismo pulmonar. Focos parcheados en vidrio esmerilado del lóbulo superior izquierdo, pueden estar en contexto inflamatorio-infeccioso.